Informe de TC de tórax

Descripción de hallazgos:
Árbol tráqueo-bronquial principal permeable. No se observan imágenes de condensación ni nódulos mayores a 4 mm. Superficies pleurales y pericardio sin alteraciones. Corazón de tamaño normal. Grandes vasos mediastínicos de calibre y trayecto normales, el tronco de la arteria pulmonar mide 24 mm. No se observan linfonodos mediastínicos aumentados de tamaño. Esqueleto torácico sin lesiones óseas traumáticas ni destructivas evidentes. Clips quirúrgicos sobreproyectados en la mama y axila derecha. Nódulo de 12 mm hacia los cuadrantes externos de la mama derecha.

Impresión diagnóstica:
Pequeño nódulo de mama derecha. Cambios quirúrgicos mamarios y en la axila derecha.